Tomografía computada de tórax
Hallazgos: Árbol traqueo-bronquial principal permeable. Pulmones adecuadamente insuflados, sin imágenes de condensación. Bandas atelectásicas bibasales. Nódulo sólido de 4 mm en el segmento lateral del lóbulo medio (imagen 188, serie 1). Nódulo sólido subpleural de 4mm en segmento lateral basal del lóbulo inferior izquierdo (197, serie 1). Superficies pleurales y pericardio sin alteraciones. Corazón de tamaño normal. Calcificaciones coronarias. Grandes vasos mediastínicos de trayecto y calibre normales. Calcificaciones del cayado aórtico. No se observan linfonodos mediastínicos aumentados de tamaño. Esqueleto torácico sin lesiones destuctivas. Espondilosis dorsal.
Impresión: Dos pequeños nódulos sólidos en el lóbulo medio y subpleural del lóbulo inferior a izquierda, inespecíficos.